TC de tórax

Hallazgos:
Árbol traqueo-bronquial principal permeable. Secreciones traqueales que se movilizan con la tos. No se observan imágenes de condensación ni nódulos mayores a 4 mm. Opacidades en vidrio esmerilado difusas con predominio en regiones de declive, principalmente en segmentos posteriores de lóbulos inferiores, asociado a en leve engrosamiento septal interlobulillar y áreas nodulares de relleno alveolar peribronquial. Nódulo calcificado de 5 mm en segmento lingular inferior, benigno. Leve enfisema paraseptal y centrolobulillar, principalmente en tercio superior de ambos pulmones. Superficies pleurales y pericardio sin alteraciones. Corazón de tamaño aumentado, dependiente del VI. Grandes vasos mediastínicos de trayecto normales. Tronco de la arteria pulmonar mide 31 mm. Placas ateromatosas cálcicas de pared aórtica, arterias coronarias y vasos supraaórticos. No se observan linfonodos mediastínicos mayores a 10 mm. Esqueleto torácico sin lesiones destructivas. DAI en subcutáneo suprapectoral izquierdo y electrodos en aurícula derecha, ventrículo derecho y vena interventricular anterior. Electrodo epicárdico izquierdo. Cambios postquirúrgicos de esternotomía, con suturas metálicas bien alineadas.

Impresión:
Hallazgos en parénquima pulmonar impresionan en el contexto de un edema pulmonar agudo. Enfisema pulmonar. Leve dilatación del tronco de la arteria pulmonar. Ateromatosis aorto-coronaria y de vasos supraaórticos.